Informe de TC de tórax
Hallazgos: Árbol tráqueo-bronquial principal permeable. Pulmones bien insuflados, sin sombras de condensación. Bandas atelectásicas bibasales. Nódulo pulmonar de 3 mm en el segmento posterior del lóbulo superior derecho Nódulo pulmonar subpleural de 3 mm en el segmento basal lateral del lóbulo inferior derecho. No se observa derrame pleural. No se observa linfonodos mediastínicos aumentados de tamaño. Corazón de tamaño normal. Grandes vasos mediastínicos de trayecto y calibre normal. Cambios degenerativos de la columna dorsal.
Impresión diagnóstica: Pequeños nódulos pulmonares de naturaleza indeterminada. Espondilosis dorsal.